TC de tórax

Descripción de hallazgos:
Tráquea y bronquios principales permeables, de calibre normal. Parénquima pulmonar de estructura sin focos de condensación. Nódulo de 6 mm en el segmento posterior del lóbulo superior derecho. Nódulo de 4 mm en el segmento apicoposterior del lóbulo superior izquierdo. Tres nódulos paracisurales en lóbulo medio de 5 mm. No se observa derrame pleural. Grandes vasos de trayecto normal. La aorta ascendente mide 30 mm y la descendente mide 25 mm. El tronco de la arteria pulmonar mide 24 mm. Corazón de pericardio sin alteraciones. No se observa linfonodos mediastínicos aumentados de tamaño.

Impresión:
Pequeños nodulos pulmonares de naturaleza indeterminada